HALLAZGOS:
Árbol traqueobronquial principal permeable. Opacidades en vidrio esmerilado de predominio subpleural en todos los lóbulos pulmonares, mayores en lóbulos inferiores. Algunos focos pequeños de vidrio esmerilado peribroncovasculares en lóbulos superiores y lóbulo medio. No se identifican focos de condensación ni nódulos sospechosos. Superficies pleurales y pericardio sin alteraciones. Corazón de tamaño normal. Calcificaciones coronarias. Grandes vasos mediastínicos de calibre normal. Adenopatías paracardíacas izquierdas de hasta 10 mm. Calcificación de 7 mm en las partes blandas de la región axilar derecha. No se observan lesiones óseas de aspecto agresivo.

IMPRESIÓN DIAGNÓSTICA:
Hallazgos altamente sospechosos de neumonía Covid 19. Adenopatías paracardíacas izquierdas. Ateromatosis coronaria.